Descripción de hallazgos:
Arteria pulmonar permeable y de calibre normal. Contenido hipodenso en segmento distal de la arteria pulmonar derecha que se extiende por las ramas segmentarias del apical anterior y del posterior del lóbulo superior. Corazón de tamaño normal sin derrame pericardico Campos pulmonares sin imágenes de condensación con enfisema centroacinar difuso y nódulo de 7 mm en base izquierda. Derrame pleural bilateral de moderada cuantía.

Impresión diagnóstica:
TEP con compromiso de arteria pulmonar derecha y ramas del lóbulo superior ipsilateral. Nodulo pulmonar inespecifico Enfisema centroacinar Derrame pleural bilateral